Hallazgos: Se observan dos tubos de drenaje en el hemitórax derecho, bien situados en el interior del tórax, uno de ellos a la altura de la articulación de la primera costilla con el esternón y otro con extremo a la altura del cayado aórtico. El derrame pleural ha disminuído significativamente, observándose leve derrame en la región posterior e inferior asociado a un engrosamiento pleural. Actualmente se observa un leve a moderado neumotórax derecho. En el parénquima, se aprecia extensa condensación del lóbulo medio, que estaba presente en el estudio previo y de los segmentos basales del lóbulo inferior. En este lóbulo se observa una colección intraparenquimatosa, de 5 x 4.2 cm con un nivel hidroaéreo, cuyos limites en la porción inferior se confunden imperceptiblemente con el derrame pleural, esta zona corresponde a un extenso foco de necrosis del parénquima y luego de la inyección de contraste endovenoso presenta leve captación en su periferia, no muy bien definida. En el hemitórax izquierdo, se aprecia leve derrame pleural y condensación en la región posterior del lóbulo inferior izquierdo. En el lóbulo superior ,se observan algunos focos parchados de condensación de distribución peribronquial. Corazón de tamaño normal. Leve derrame pericárdico. Linfonodos mediastínicos paratraqueales derechos aumentados de tamaño, más probablemente reactivos. En la pared torácica se observa colección aérea que se ubica en relación a los tubos pleurales y posterior a estos, que se ubica en situación subcostal.
Impresión: Control de pleuroneumonia derecha. Disminución significativa del derrame pleural derecho. Leve a moderado neumotórax. Persistencia de condensaciones en el lóbulo medio y lóbulo inferior derecho, con extenso foco de necrosis en el lóbulo inferior. Leve derrame pleural izquierdo. Las opacidades del lóbulo superior izquierdo impresionan también estar dados por compromiso infeccioso. Leve derrame pericárdico. Colecciones aéreas subcostales derechas. En la pared torácica se observa moderado enfisema que se ubica en la región lateral y posterior adyacente a la superficie costal.